Hallazgos:
Árbol traqueo-bronquial principal permeable. Pequeños focos de relleno alveolar en la periferia del segmento posterior del lóbulo superior derecho. Patrón en mosaico difuso bilateral, con áreas parchadas de vidrio esmerilado, sin atrapamiento aéreo significativo en espiración. Nódulo sólido subpleural de 9 mm en segmento basal anterior del lóbulo inferior derecho (imagen 233) No se observa derrame pleural ni pericárdico Corazón aumentado de tamaño. Extensa ateromatosis coronaria. Imagen lineal hipodensa subendocàrdica en la pared lateral e inferior de los tercio medio y apical del VI. Grandes vasos mediastínicos de trayecto y calibre conservados. Ateromatosis aórtica calcificada severa y de vasos supraaórticos, con estenosis crítica del origen de la arteria subclavia izquierda. No se observan linfonodos mediastínicos mayores de 10 mm. Esqueleto torácico sin lesiones traumáticas ni infiltrativas. Muy pequeña hernia hiatal por deslizamiento. Pequeña calcificación mamaria derecha, inespecífica.

Impresión diagnóstica:
Vidrio esmerilado difuso bilateral y pequeños focos de relleno alveolar del lóbulo superior derecho, que pueden ser de origen inflamatorio. Nódulo subpleural del lóbulo inferior derecho, de naturaleza indeterminada. Extensa ateromatosis aortocoronaria y estenosis crítica del origen de la arteria subclavia izquierda. Cardiomegalia. Secuela isquémica medio - apical del VI. Pequeña hernia hiatal.